HALLAZGOS: Vía aérea central permeable, de calibre conservado, no hay evidencias de bronquiectasias. Con respecto al estudio previo persiste un patrón micronodular de distribución perilinfática y predominio en los lóbulos superiores que no ha variado significativamente. En la región dorsal del lóbulo superior izquierdo persiste una masa pulmonar de bordes espiculados, que en el plano axial presenta diámetros aproximados de 3,7 x 2,6 cm y que no ha variado significativamente en cuanto a tamaño ni demás características con respecto a estudio previo disponible. No se han agregado nuevas lesiones pulmonares. Múltiples adenopatías mediastínicas, con calcificación parcial. Aorta torácica de calibre normal, con calcificación del arco, calcificaciones coronarias. Corazón de tamaño normal. No observo derrame pericárdico. Las imágenes del abdomen superior muestran cambios post quirúrgicos de gastrectomía parcial, un quiste en el riñón izquierdo, y un divertículo de la segunda porción del duodeno.
IMPRESIÓN: Control de silicosis, con una masa pulmonar del lóbulo superior izquierdo, cuyas características y evolución indican que corresponde a fibrosis masiva progresiva. Al compara con estudio previo disponible no hay variaciones significativas. Ateromatosis aorto-coronaria. Quiste renal izquierdo.